Tomografía computada de tórax
Hallazgos: Arbol traqueobronquial principal permeable. No se observan focos de condensación ni nódulos sólidos mayores a 3 mm. Pequeños quistes enfisematosos izquierdos. Opacidad fusiforme en la língula con densidad de hasta 40 UH, de contornos bien delimitados, con tenue menor densidad en la periferia y que puede corresponder a un broncocele. Banda atelectásica en segmento lingular. Derrame pleural de leve cuantía bilateral mayor a izquierda, sin engrosamiento pleural evidente. Superficies pleurales y pericárdicas sin alteraciones. Grandes vasos mediastínicos son de trayecto conservado. Aorta ascendente mide 38 mm, la aorta descendente 32 mm y el tronco de la arteria pulmonar 32 mm. Linfonodos mediastínicos no están aumentados de tamaño, linfonodo paratraqueal derecho mide 9,5 mm en su eje menor. Esqueleto óseo sin lesiones.
Impresión: Derrame pleural leve bilateral mayor a izquierda. Aumento de diámetro de tronco de arteria pulmonar que puede traducir hipertensión pulmonar. Lesión fusiforme en la língula de aspecto no agresivo. Para mejor caracterización puede ser útil evaluar con uso de contraste EV.